TC de tórax

Descripción de hallazgos:
Árbol traqueo-bronquial principal permeable. Leve engrosamiento parietal difuso. No se observa imágenes de condensación ni nódulos mayores de 5 mm. Pequeñas osificaciones dendritiformes bibasales. Superficies pleurales y pericardio sin alteraciones. Corazón de tamaño normal. Grandes vasos mediastínicos de trayecto y calibre normales. Ausencia de representación de la vena yugular interna derecha, sugerente de trombosis crónica. No se observa linfonodos mediastínicos ni axilares aumentados de tamaño. Esqueleto torácico sin lesiones traumáticas ni infiltrativas evidentes. Imagen nodular con densidad de tejido adiposo bien delimitada en el plano muscular de la pared torácica posterolateral derecha de 63 mm, posiblemente lipoma, sin cambios. Pequeña discontinuidad del hemidiafragma izquierdo de 9 mm ocupada por tejido adiposo, sin cambios. Reservorio de quimioterapia en región pectoral izquierda con catéter subclavio izquierdo con extremo distal en vena cava superior.

Impresión:
Sin evidencias de diseminación secundaria.